Tomografía computada de tórax

Descripción de hallazgos:
Examen técnicamente adecuado, con buena opacificación de la arteria pulmonar y sus ramas. No se observan defectos de llenado en el árbol arterial pulmonar compatibles con trombos. Tronco de la arteria pulmonar de 27 mm de diámetro. Cámaras cardiacas de tamaño conservado, con relación VD/VI < 1. Calcificación leve de arterias coronarias. Grandes vasos mediastínicos sin alteraciones. Calcificación leve de aorta descendente. No se observan linfonodos mediastínicos aumentados de tamaño. Superficies pleurales y pericardio sin alteraciones. Árbol traqueo-bronquial principal permeable. Parénquima pulmonar de volumen y arquitectura conservados. Opacidades en vidrio esmerilado parcheadas, de distribución periférica y peribroncovascular, escasas opacidades en banda y líneas subpleurales que comprometen todos los lóbulos. Cambios degenerativos en columna dorso-lumbar. Nódulos tiroideos derechos.

Impresión diagnóstica:
Examen sin evidencias de tromboembolismo pulmonar. Hallazgos compatibles con patrón típico de neumonía por COVID 19. Nódulo tiroideo.